TOMOGRAFÍA COMPUTADA DE TÓRAX
HALLAZGOS: Examen técnicamente adecuado, con buena opacificación de la arteria pulmonar y sus ramas. En la rama para el segmento basal posterior del lóbulo inferior derecho se identifica un defecto de llene central, que produce dilatación de la arteria, compatible con trombo de aspecto agudo, asociado a la presencia de focos de vidrio esmerilado y relleno alveolar en el mismo segmento, que pueden estar en contexto de infarto pulmonar. No se identifican otros defectos de llene en las ramas arteriales pulmonares sugerentes de trombos. Tronco de la arteria pulmonar de 26 mm de diámetro. Cámaras cardiacas de tamaño conservado, con relación VD/VI < 1. Grandes vasos mediastínicos sin alteraciones. Placas calcificadas aórticas. No se observan linfonodos mediastínicos aumentados de tamaño. Adenopatía hiliar derecha de 14 mm. Superficie pleural y pericardio sin alteraciones. Árbol traqueo-bronquial principal permeable. Leve engrosamiento las paredes bronquiales del lóbulo inferior izquierdo principalmente hacia su segmento basal posterior. Extenso enfisema pulmonar centroacinar y paraseptal. No se identifican nódulos pulmonares sospechosos mayores de 5 mm. Bocio tiroideo difuso. Esqueleto torácico sin lesiones evidentes.
IMPRESIÓN: Tromboembolismo pulmonar subsegmentario basal posterior derecho de aspecto agudo, asociado a signos de infarto pulmonar. Severa enfisema pulmonar. Adenopatía hiliar derecha, inespecífica. Ateromatosis aórtica. Bocio tiroideo difuso.